Informe de TC de tórax
Hallazgos: Árbol traqueo bronquial principal permeable. Pulmones adecuadamente insuflados. No se observan imágenes de condensación. Finas opacidades reticulares subpleurales basales. Se observan dos nódulos menores de 3 mm, uno en el segmento medial del lóbulo medio (imagen 96). Múltiples nódulos bilaterales menores de 4 mm, calcificados, sugerentes de granulomas. Superficies pleurales y pericardio sin alteraciones. Corazón de tamaño normal. Grandes vasos mediastínicos de calibre y trayecto normales. Placas calcificadas aórticas. Linfonodos subaórticos, paratraqueales inferiores derechos izquierdos, calcificados. No se observan otros linfonodos mediastínicos aumentados de tamaño. Cambios degenerativos de los cuerpos vertebrales dorsales. Pequeña hernia de Bochdalek izquierda. Pequeña hernia hiatal.
Impresión diagnóstica: Sin evidencia de diseminación de enfermedad de base. Diminuto nódulo en lóbulo medio, de aspecto indeterminado. Ateromatosis aórtica. Hernia de Bochdalek izquierda. Hernia hiatal.